Tomografía computada de tórax

Hallazgos:
Examen con artefactos de movimiento respiratorio y poco inspirado. Tráquea y bronquios principales permeables. Pulmones sin imágenes de condensación. No se observa nódulos sospechosos. No se identifica derrame pleural. Corazón de tamaño normal, calcificaciones parietales coronarias. Grandes vasos mediastínicos de calibre y trayecto conservado. Ateromatosis aórtica. No se identifica linfonodos mediastínicos aumentados de tamaño. Cambios degenerativos discovertebrales. No se observa lesiones infiltrativas ni traumáticas en el esqueleto torácico.

Impresión:
Ateromatosis aortocoronaria.